Informe de TC de tórax

Descripción de hallazgos:
Tráquea y bronquios principales permeables. No se observa imágenes de condensación ni nódulos sospechosos. Pequeños nódulos pulmonares calcificados derechos, benignos. Opacidades lineales atelectásicas en língula y base izquierda. Pericardio y superficie pleural sin alteraciones. Corazón de tamaño normal. Grandes vasos mediastínicos de calibre y trayecto normales. No se observa adenopatías mediastínicas. Esqueleto torácico sin lesiones destructivas ni infiltrativas evidentes.

Impresión:
Examen sin hallazgos patológicos.